TC DE TÓRAX

HALLAZGOS:
Árbol traqueo-bronquial principal permeable. No se observa focos de condensación. Nódulos poligonales adyacentes a la cisura mayor derecha (imágenes 151 y 164), compatibles con linfonodos pulmonares, sin cambios. Pequeño nódulo en el segmento inferior de la língula (imagen 229), sin cambios. No han aparecido nuevos nódulos. Superficies pleurales y pericardio sin alteraciones. Corazón de tamaño normal. Grandes vasos mediastínicos de calibre y trayecto normales. Placas de ateroma calcificadas en el arco aórtico y en el origen de los vasos supraaórticos. No se observa linfonodos mediastínicos aumentados de tamaño. Esqueleto torácico sin lesiones traumáticas ni infiltrativas evidentes. Reservorio de quimioterapia sobre músculo pectoral derecho, y su catéter con extremo distal en vena cava superior.

IMPRESIÓN DIAGNÓSTICA:
Control de nódulos pulmonares bilaterales, estables.